TC de tórax

Hallazgos:
Árbol traqueo bronquial principal permeable. Insuflación pulmonar adecuada, Nódulo paracisural de 4 mm de diámetro en el segmento lateral del lóbulo medio. Nódulo periférico de 4 mm de diámetro en el segmento medial del lóbulo medio. Nódulo periférico de 5 mm de diámetro en el segmento basal lateral del lóbulo inferior izquierdo. Nódulo periférico de 3 mm de diámetro en el segmento apico posterior del lóbulo superior izquierdo. No se observa linfonodos mediastinicos aumentados de tamaño. Escaro remanente timico en mediastino anterior. Cámaras cardiacas de tamaño normal.

Impresión:
Pequeños nódulos pulmonares de naturaleza indeterminada. Escaso remanente tímico en mediastino anterior.